TC DE TÓRAX
DESCRIPCIÓN DE HALLAZGOS: Nódulo tiroideo derecho de 4,5 x 5,5 mm. Gruesa calcificación en lóbulo tiroideo izquierdo de 15,5 x 7,5 mm. Árbol tráqueo-bronquial principal permeable. Grandes vasos mediastínicos de trayecto y calibre normal, identificándose placas cálcicas parietales en arteria innominada y aorta. Opacidades lineales parenquimatosas en ambos vértices pulmonares, algunas de base pleural y retracción central peribroncovascular asociado a disminución de volumen en LSD, de aspecto residual. No hay signos de enfermedad insterticial. Leve enfisema centrolobulillar en base pulmonar derecha Nódulo de 3 mm. en el segmento apical del LSD. Nódulo de 5 mm. en el segmento apicoposterior del LSI. Nódulo de 5 mm. en el segmento superior del LII. Nodulo de 4 mm. en el segmento basal lateral del LII. Varios nódulos calcificados el mayor de ellos de 2,5 mm. en el segmento lateral del lóbulo medio. Linfonodos calcificados mediastínicos anteriores y subcarinales. No se observa derrame pleural Corazón de tamaño normal.
IMPRESIÓN: Nódulos pulmonares bilaterales, de naturaleza indeterminada. Nódulo tiroideo derecha y calcificación tiroidea izquierda. Ateromatosis calcica aortica.